Hallazgos:
El pequeño nódulo del lóbulo superior izquierdo no presenta variaciones. En el mediastino ha aumentado de tamaño la adenopatía prevascular, actualmente mide 3,7 x 2 cm. y previamente medía 3,2 x 1,3. También hay una adenopatía en la ventana aorto pulmonar que ha aumentado de tamaño, medía 1,2 cm. actualmente mide 1,5. El resto de las adenopatías mediastínicas no presentan variaciones. Grandes vasos de configuración y calibre normal. Corazón de tamaño conservado. Superficies pleurales normales.

Impresión:
Aumento de tamaño de la adenopatías mediastinicas, especialmente la adenopatía prevascular.